Tomografía computada de tórax

Hallazgos:
Vía aérea principal permeable. No se observa focos de condensación. Múltiples imágenes nodulares centrolobulillares mal definidas pulmonares bilaterales, con un tenue halo en vidrio esmerilado, de márgenes estrellados y predominio en lóbulos superiores, aunque hay algunas más confluentes en la región basal del lóbulo inferior izquierdo. No se observa derrame pleural. Grandes vasos mediastínicos de trayecto y calibre conservados. Corazón de tamaño normal. Linfonodos cervicales inferiores de hasta 8 mm a izquierda. Linfonodos mediastínicos menores de 10 mm. Linfonodos axilares bilaterales de hasta 22 mm.

Impresión diagnóstica:
Nódulos pulmonares bilaterales inespecíficos, pudieran ser de origen inflamatorio - infeccioso. Linfonodos cervicales inferiores y axilares bilaterales levemente aumentados de tamaño.